INFORME DE TC DE TÓRAX

HALLAZGOS:
Vía aérea central permeable. No se observa focos de condensación ni nódulos sospechosos. Nódulo sólido en la periferia del segmento basal superior izquierdo (imagen 180) de 3 mm. Nódulo sólido, poligonal y subpleural, basal lateral izquierdo de 5 mm (imagen 225), con características de linfonodo intrapulmonar, benigno. Superficies pleurales sin alteraciones. Corazón de tamaño normal. Pericardio fino. Grandes vasos mediastínicos de trayecto y calibre normal. No se observa adenopatías mediastínicas. Linfonodos calcificados axilares izquierdos, de aspecto residual y sin significado patológico actual. Esqueleto torácico sin lesiones de aspecto agresivo.

IMPRESIÓN:
Pequeño nódulo pulmonar izquierdo de aspecto benigno (Lung-RADS 2).